Informe de TC de tórax
Hallazgos: Tráquea y bronquios principales permeables, de calibre normal. Pulmones con una difusa alteración de su arquitectura, correspondiente a tractos fibrosos retractiles pleuroparenquimatosos, tanto de la superficie mediastínica como parietal bilateral, lo que se asocia a áreas hipovasculares e hipodensas del parénquima pulmonares hacia el lóbulo inferior izquierdo. Aorta torácica con calcificación moderada a severa, también presente en arterias coronarias. Corazón de tamaño normal. Arteria pulmonar presenta un calibre de 31 mm. Esófago torácico levemente dilatado. Tiroides levemente aumentada de tamaño.
Impresión diagnóstica: Enfermedad pulmonar difusa con patrón de fibroelastosis pleuropulmonar. Leve dilatación esofágica. Ateromatosis cálcica aorto coronaria.